Hallazgos:
Examen limitado por artefacto de movimiento respiratorio, en especial en los lóbulos inferiores. Se logra adecuada opacificación de la arteria pulmonar, la que es de calibre normal a nivel de su tronco principal. No se identifica defectos de llene sugerentes de trombos en estas condiciones. Grandes vasos mediastínicos de configuración habitual. Linfonodos aumentados de tamaño mediastínicos, para aórticos y prevasculares de hasta 14mm, inespecíficos. Árbol traqueo-bronquial de calibre normal y permeable. Pulmones regularmente insuflados. Se observa septos engrosados bibasales, como signo de engrosamiento del intersticio probablemente secundario a cierto grado de congestión pulmonar. Derrame pleural bilateral, asociado a atelectasias bibasales, mayores a derecha. Corazón aumentado de tamaño, sin signos de derrame pericardico. Imagen nodular de 19mm en el mediastino superior, aparentemente dependiente del istmo tiroideo.

Impresión:
Examen negativo para trombo embolismo pulmonar. Derrame pleural bilateral, asociado a atelectasias basales bilaterales, mayor a derecha. Cardiomegalia, asociado a algunos signos de congestión pulmonar. Adenopatías mediastínicas, inespecíficas. Imagen sugerente de bocio intratorácico.